Tomografía computada de tórax
Descripción de hallazgos: Persisten numerosas opacidades focales nodulares en ambos pulmones de distribución peribronquiolar, algunas con imágenes quísticas en su interior, que impresionan corresponder a dilataciones bronquiolares. No se observan cambios significativos en el tamaño de las lesiones al comparar con examen previo ni aparición de nuevos nódulos. Impactación mucosa en bronquios subsegmentarios de lobulo superior derecho e inferior izquierdo, algunos de los cuales se observan dilatados. Pequeña formación quística de 9 mm de diámetro en el segmento basal lateral del lóbulo inferior izquierdo, sin cambios. Traquea y bronquios principales permeables. No se observa derrame pleural. Suturas metálicas en el pulmón derecho en zonas de biopsia previa. Calcificaciones parietales aórticas. Corazón de tamaño normal. No se observa derrame pericardico. No se observa linfonodos mediastínicos aumentados de tamaño.
Impresión: Control de nódulos pulmonares sin variaciones significativas respecto a examen previo. Posiblemente corresponden a focos neumónicos organizados. Bronquiectasias e impactación mucosa de via aérea pequeña.